HALLAZGOS: Árbol tráqueo-bronquial principal permeable. No se observan imágenes de condensación. Áreas con atenuación en vidrio esmerilado y opacidades reticulares finas de predominio en periferia de lóbulos inferiores, asociado a algunos bronquios levemente dilatados. Dos formaciones quísticas aisladas en las bases. No se observa derrame pleural. Grandes vasos mediastínicos de trayecto y calibre normal. Ateromatosis aórtica y calcificaciones parietales que comprometen principalmente el cayado y aorta descendente, escasas en aorta ascendente. Ateromatosis coronaria con compromiso de tres vasos. No se observa linfonodos mediastínicos aumentados de tamaño. Corazón de tamaño normal.
IMPRESIÓN DIAGNÓSTICA: Ateromatosis aórtica y de arterias coronarias. Opacidades lineales y en vidrio esmerilado basales periféricas que pueden corresponder a signos de una enfermedad pulmonar intersticial inicial.